TC de tórax

Hallazgos:
Árbol tráqueo-bronquial principal permeable. Fina banda densa en el lumen del bronquio basal comun del lóbulo inferior izquierdo, posiblemente secreciones mucosas.. Opacidades residuales apicales bilaterales asociadas a bronquiectasias. Lesión de aspecto cicatricial en el segmento superior del lóbulo inferior izquierdo asociada a bronquiectasia por tracción . Bronquiectasias cilindricas en ambos lóbulos superiores e inferioes, asociado a patrón en mosaico. Grandes vasos mediastínicos de trayecto y calibre normal. Aorta ascendente de 28mm, descendente 22mm, tronco aorta pulmonar de 23mm de diámetro. Se observa calcificación parietal en arco aórtico que se continúa en región proximal de subclavia izquierda. Numerosos nódulos pulmonares calcificados de hasta 3mm en lóbulos superiores. No se observa derrame pleural. No se observa linfonodos mediastínicos aumentados de tamaño. Linfonodo calcificado subcarinal de 6mm. Corazón de tamaño normal. Nódulo calcificado del lóbulo derecho del tiroides.

Impresión:
Sin evidencias de enfermedad pulmonar difusa tipo fibrosis pulmonar. Bronquiectasias asociado a áreas de patrón en mosaico compatible con compromiso de la vía aérea pequeña (bronquiolitis constrictiva) Nódulo tiroideo calcificado.